TC de tórax
Hallazgos: Artefacto por movimiento respiratorio hacia las bases pulmonares. Vía aérea principal permeable. Pulmones disminuidos de volumen. No se observa focos de condensación. Enfermedad pulmonar difusa caracterizada por bronquiolectasias por tracción de predominio periférico y basal, con áreas de panalización y algunas opacidades en vidrio esmerilado. Destaca que el compromiso fibroso de los lóbulos superiores y de predominio anterolateral y algunas zonas de quistes de mayor tamaño en los lóbulos inferiores. No se observa nódulos de carácter sospechoso. Superficie pleural lisa, sin derrame. Dilatación del tronco arteria pulmonar, mide 33 mm. Calcificaciones parietales aórticas y en troncos supraaórticos. Corazón de tamaño normal, no se observa derrame pericárdico. Hernia hiatal por deslizamiento y leve dilatación del esófago proximal. Linfonodos mediastínicos de tamaño normal. No se observan lesiones óseas destructivas.
Impresión: Enfermedad pulmonar difusa fibrosante, con patrón compatible con UIP. Dilatación de la arteria pulmonar, sugerente de hipertensión pulmonar. Pequeña hernia hiatal y dilatación esofágica. Ateromatosis aórtica.